TC de tórax
Hallazgos: Adecuado contraste del tronco de la arteria pulmonar de adecuado contraste hacia sus ramas segmentarias. No se observan dilataciones ni imágenes endoluminales sugerentes de trombos. Aorta y vasos supraaórticos de calibre conservado y permeables. Cavidades cardíacas sin alteraciones. Engrosamiento pericárdico mayor hacia la región posterior compatible con derrame pericárdico. Algunos linfonodos paratraqueales superiores e inferiores y paraaórticos de hasta 10 mm de diámetro mayor. Tráquea de calibre conservado, con presencia de secreciones que ocupan parcialmente el lumen a nivel de la carina. Bronquios principales de calibre conservado y permeable. Tubo endotraqueal con su extremo distal a 4 cm de la carina. Atelectasia de segmentos posteriores de ambos lóbulos inferiores. Derrame pleural bibasal, algo mayor a derecha.
Impresión: Atelectasia de segmentos posteriores de ambos lóbulos inferiores. Derrame pericárdico leve. Derrame pleural bibasal.